TC DE TÓRAX

HALLAZGOS:
Examen con opacificación límite de la arteria pulmonar y sus ramas, en estas condiciones, se identifica un defecto de llene completo con mayor calibre del vaso en la arteria para el segmento medial del lóbulo medio, con aspecto de trombo agudo. Otro defecto de llenado central similar en la arteria lobar inferior izquierda, con extensión a la rama segmentaria basal posterior. El tronco de la arteria pulmonar mide 34 mm de diámetro. Corazón de tamaño normal, con relación VD/ VI < a 1. La AC izquierda se une al tronco braquiocefálico derecho, como variante anatómica. Leve dilatación de la raíz aórtica en este estudio no ha gatillado. Catéteres venosos subclavios bilaterales, ambos con extremos distales en la vena braquiocefálica izquierda. Adenopatía paratraqueal inferior derecha y pequeñas adenopatías cervicales inferiores izquierdas de hasta 12 mm. Superficies pleurales y pericardio sin alteraciones. Árbol traqueo-bronquial principal permeable. Tubo traqueal con extremo distal en bronquio fuente derecho. Leve menor extensión y densidad de las opacidades en vidrio esmerilado en los lóbulos superiores y leve aumento de los focos de condensación en los aspectos posteriores de los lóbulos inferiores. Esqueleto torácico sin lesiones de aspecto agresivo. Sonda de alimentación con extremo distal a nivel infradiafragmático. Esteatosis hepática.

IMPRESIÓN DIAGNÓSTICA:
Tromboembolismo pulmonar agudo lobar izquierdo y segmentario bilateral, sin signos de sobrecarga ventricular derecha. Dilatación del tronco de la arteria pulmonar. Intubación monobronquial derecha. Leve progresión de los focos de condensación en los lóbulos inferiores. Leve dilatación de la raíz aórtica.